Tomografía computada de tórax
Descripción de hallazgos: Árbol traqueo-bronquial principal permeable. No se observa focos de condensación. Signos de enfermedad pulmonar difusa caracterizada por leve aumento de las áreas parcheadas de vidrio esmerilado principalmente peribroncovascular, asociadas a engrosamiento septal, con predominio basal, algunas con bronquiectasias y bronquiolectasias por tracción. No se observa panalización. Nódulos pulmonares del segmento basal lateral del lóbulo inferior izquierdo sin cambios significativos respecto estudio previo. Superficies pleurales y pericardio sin alteraciones. Corazón de tamaño normal. Escasas calcificaciones en el plano valvular aórtico. Grandes vasos mediastínicos de trayecto y calibre normales. No se observa linfonodos mediastínicos aumentados de tamaño. Linfonodo de 6 mm paracardíaco derecho, sin cambios. Esqueleto torácico sin lesiones.
Impresión: Enfermedad pulmonar difusa con patrón inconsistente con UIP, con predominio de vidrio esmerilado, con leve progresión. Entre los diagnósticos diferenciales considerar enfermedad colágeno - vascular. Nódulos pulmonares sin cambios significativos.